Informe de TC de tórax
Descripción de hallazgos: Examen técnicamente adecuado, con buena opacificación de la arteria pulmonar y sus ramas. No se observan defectos de llene en el árbol arterial pulmonar compatibles con trombos. Tronco de la arteria pulmonar de tamaño normal, mide 30 mm de diámetro. Cámaras cardiacas de tamaño conservado, con relación VD/VI < 1. Leve engrosamiento difuso del pericardio. Grandes vasos mediastínicos sin alteraciones. No se observan linfonodos mediastínicos aumentados de tamaño. Superficies pleurales y pericardio sin alteraciones. Árbol traqueo-bronquial principal permeable. Atelectasias subsegmentarias en LM, língula y bibasales. No se observa imágenes de condensación ni nódulos. Esqueleto torácico sin lesiones traumáticas ni infiltrativas evidentes.
Impresión diagnóstica: Sin evidencias de tromboembolismo pulmonar. Atelectasias subsegmentarias bilaterales.